ANTECEDENTES CLÍNICOS: Baja de peso estudio. Enfermedad por reflujo gastroesofágico.
HALLAZGOS: Árbol traqueo-bronquial principal permeable. Leve dilatación bronquial cilíndrica difusa e impactaciones mucosas de la vía aérea distal. No se observa imágenes de condensación. Atelectasias de aspecto crónico segmentarias lingular y en el lóbulo medio. Trazas de enfisema centrolobulillar. Opacidades nodulares de distribución centrolobulillar asociadas a tenue vidrio esmerilado en los segmentos posterior del lóbulo superior derecho y apicoposterior de lóbulo superior izquierdo. Superficies pleurales y pericardio sin alteraciones. Corazón de tamaño normal. Grandes vasos mediastínicos de trayecto y calibre normales. Ateromatosis parcialmente calcificada del arco aórtico, aorta descendente, vasos supraaórticos y arterias coronarias. No se observa linfonodos mediastínicos aumentados de tamaño. Esqueleto torácico sin lesiones de aspecto agresivo. Espondilosis multisegmentaria. Secuelas de fracturas costales izquierdas. Pequeña hernia hiatal por deslizamiento.
IMPRESIÓN: Opacidades nodulares en los lóbulos superiores, que pueden ser de origen inflamatorio. Algunas bronquiectasias bilaterales. Ateromatosis aortocoronaria.